HALLAZGOS:
Vía aérea central permeable. Pulmones bien insuflados, parénquima pulmonar de volumen y arquitectura conservados, sin áreas de condensación. Nódulo de 4 mm en lóbulo inferior izquierdo (imagen 103). Las superficies pleurales y el pericardio no muestran alteraciones. Corazón y vasos del mediastino de calibre y trayecto normales. Discreta ateromatosis de arco y de los troncos supraaórticos. No hay alteración de la pleura, ni pericardio. Prótesis mamaria izquierda.

IMPRESIÓN DIAGNÓSTICA:
Pequeño nódulo pulmonar de naturaleza indeterminada. Discreta ateromatosis aórtica.